Informe de TC de tórax

Hallazgos:
Moderado hidroneumotórax derecho, el componente líquido presenta densidad de agua y no se observa nódulos o áreas de realce de la pleura. Vía aérea principal permeable. Atelectasia parcial del pulmón derecho. Pulmón izquierdo sin alteraciones significativas. Pequeño nódulo pulmonar de 2 mm en el segmento basal posterior del lóbulo inferior izquierdo. No se observa nódulos de morfología sospechosa en las porciones evaluables de parénquima. Grandes vasos mediastínicos permeables y de calibre normal. Corazón de tamaño normal, no se observa derrame pericárdico. Linfonodos mediastínicos de tamaño normal. Várices rodeando el tercio distal del esófago, Esqueleto torácico sin lesiones de aspecto agresivo.

Impresión diagnóstica:
Moderado hidroneumotórax derecho. Várices periesofágicas.